TC de tórax

Antecedentes clínicos:
Neumonía basal derecha, tabaquismo crónico activo (IPA 40), enfermedad renal crónica en hemodiálisis.

Descripción de hallazgos:
Vía aérea principal permeable. Foco de condensación periférico que compromete principalmente el segmento basal lateral del lóbulo inferior derecho. Leve engrosamiento septal liso los lóbulos inferiores. Leve derrame pleural bilateral, mayor a izquierda. Grandes vasos del mediastino calibre conservado. Corazón aumentado de tamaño. Leve derrame pericárdico. Linfonodos mediastínicos paratraqueales superiores e inferiores bilaterales y subcarinales levemente aumentados de tamaño hasta 11 mm. Catéter central izquierdo con extremo distal insinuado vena cava inferior. Aumento difuso de la densidad del tejido adiposo subcutáneo de la pared toracoabdominal compatible con edema. Líquido libre peritoneal laminar perihepático y linfonodos retroperitoneales levemente aumentados de tamaño. Aumento difuso de la densidad ósea, posiblemente en contexto de enfermedad renal crónica. No se observa fracturas en el esqueleto torácico.

Impresión diagnóstica:
Foco condensación del lóbulo inferior derecho. Leve derrame pleural bilateral. Leve derrame pericárdico y leve ascitis. Cardiomegalia. Algunos signos de edema pulmonar.